Informe de TC de tórax
Descripción de hallazgos: Árbol tráqueo-bronquial principal permeable. Grandes vasos mediastínicos de trayecto normal. Arteria pulmonar aumentada de calibre hasta 35 mm. Pulmones bien insuflados, sin imágenes de condensación. Patrón micronodular bilateral difuso de distribución al azar. Imágenes quísticas pulmonares bilaterales, la mayor de 29 mm en el lóbulo inferior derecho. No se observa derrame pleural. No se observa linfonodos mediastínicos aumentados de tamaño. Corazón de tamaño normal, con algunas áreas miocárdicas de infiltración adiposa.
Impresión: Patrón micronodular pulmonar bilateral al azar, que dado el diagnóstico de la paciente pudiera corresponder a hiperplasia micronodular multifocal de neumocitos. Sin embargo, se deben considerar entre los diagnósticos diferenciales implantes secundarios e infección con diseminación miliar. Pequeños quistes pulmonares bilaterales que impresionan en contexto de enfermedad de base.